HALLAZGOS: Árbol traqueo bronquial principal permeable. Parénquima pulmonar de estructura normal, sin focos de condensación ni nódulos pulmonares. Leve enfisema paraseptal en LSI. Tenues opacidades focales en vidrio esmerilado en el lóbulo superior derecho y segmento superior del lóbulo inferior derecho. Superficies pleurales sin alteraciones No se observa derrame pleural. Grandes vasos mediastínicos de calibre normal. Corazón de tamaño normal. Pericardio sin alteraciones. Linfonodos mediastínicos de tamaño normal. Esófago yeyuno anastomosis.
IMPRESIÓN: Examen sin hallazgos de diseminación intratorácica de su enfermedad de base. Opacidades focales en vidrio esmerilado, posiblemente de naturaleza inflamatoria-infecciosa.